Hallazgos: Se obtuvo adecuada representación del territorio arterial pulmonar con la inyección de contraste endovenoso. No se encontró defectos de llene en la arteria pulmonar ni sus ramas. Tronco de la arteria pulmonar tiene un calibre de 2,7 cm. Corazón de tamaño normal. Aorta torácica de calibre conservado, sin alteraciones parietales. Derrame pleural bilateral de leve cuantía. Condensación atelectásica de segmentos basales de ambos lóbulos inferiores. No observo derrame pericárdico. No hay adenopatías mediastínicas. En ventana ósea de advierte una alteración difusa del trabeculado óseo, que puede responder a su enfermedad de base y aplastamientos vertebrales de de 6°, 7° y 12° cuerpos dorsales. Fractura desplazada del cuerpo del esternon. Nódulo tiroideo izquierdo hipodenso, sugiero estudio con ultrasonido. Cortes abdominales muestran signos de daño hepático crónico e imágenes quísticas en ambos riñones.
Impresión diagnóstica: Sin evidencias de tromboembolismo pulmonar actual. Derrame pleural bilateral, asociado a atelectasias bibasales. Aplastamientos vertebrales múltiples. Fractura esternal. Nódulo tiroideo izquierdo. Signos de daño hepático crónico.